TOMOGRAFÍA COMPUTADA DE TÓRAX

DESCRIPCIÓN DE HALLAZGOS:
Árbol traqueo-bronquial principal permeable. Pulmones bien insuflados, sin imágenes de condensación. Pequeño quiste enfisematoso en el lóbulo superior izquierdo. Nódulos pulmonares bilaterales de hasta 3 mm de diámetro. No se observa derrame pleural. Grandes vasos mediastínicos de trayecto y calibre normales. Aorta ascendente mide 33 mm, y su porción descendente alcanza 24 mm. El tronco de la arteria pulmonar mide 22mm. Calcificaciones parietales aórticas. Linfonodos periesofágicos levemente aumentados de tamaño. Corazón de tamaño normal.

IMPRESIÓN:
Nódulos pulmonares pequeños, menores de 4 mm de naturaleza indeterminada. Aterosclerosis aórtica.